Tomografía computada de tórax
Hallazgos: Se observan signos de una enfermedad pulmonar intersticial difusa caracterizada por extensas áreas de compromiso reticular en ambos pulmones, hallazgo que estaba presente también en exámenes previos. Al comparar con estos se observa el aumento del reticulado y aparición de extensas áreas de aumento de densidad en vidrio esmerilado también de distribución difusa. No se observan nódulos ni áreas de panalización. Superficies pleurales normales, sin derrame. Grandes vasos de calibre normal. Ateromatosis aórtica. Corazón de tamaño conservado. No se observan linfonodos hiliares o mediastínicos aumentados de tamaño. Leve enfisema subcutáneo que se distribuye alrededor de la vena ácigos y algo superior a esta. No se observa neumotórax.
Impresión diagnóstica: Hallazgos compatibles con enfermedad pulmonar intersticial difusa. La aparición de extensas áreas de vidrio esmerilado plantean la posibilidad de una agudización de su compromiso pulmonar o una infección oportunista. Leve neumomediastino.